Informe de TC de tórax

Hallazgos:
Arbol tráqueo bronquial principal de calibre normal y permeable. Se identifican extensas zonas de condensación pulmonar, confluentes, de predominio peribronco vascular, asociada a algunas áreas en vidrio esmerilado, que predominan en los dos tercios pulmonares superiores. Leve cantidad de derrame pleural bilateral. No hay signos de neumotórax. Aorta torácica, de calibre normal. El diámetro de la arteria pulmonar se encuentra aumentado de hasta 35 mm. medido a nivel de su tronco. Silueta cardíaca aumentada de tamaño, no se identifica derrame pericárdico. No se observan linfoadenopatías mediastínicas.

Impresión diagnóstica:
Condensación pulmonar bilateral, que por su distribución y características pueden corresponder a hemorragia alveolar en el contexto de Lupus. Los diagnosticos diferenciales incluyen neumonia bacteriana multifocal, neumonitis lupica, neumonia organizada Leve derrame pleural bilateral. Signos de hipertensión pulmonar.